Hallazgos: Aorta y arteria pulmonar de calibre normal. Corazón de tamaño normal. No se observan signos de derrame pericárdico. No se observan adenopatías mediastínicas. Tráquea y bronquios principales permeables. Pulmones bien insuflados. Leve neumotórax derecho con tubo de drenaje pleural con extremo en la región anterior y apical del hemitórax derecho. Imagen quística de 11 mm en el segmento posterior del lóbulo superior derecho. En el segmento basal lateral del pulmón derecho se observa una pequeña imagen nodular de 5 mm. Leve derrame pleural derecho. No se observan focos de condensación. No se observan imágenes de enfisema o blebs a izquierda.
Impresión: Leve neumotórax derecho con tubo de drenaje pleural bien situado, con imagen quística de 11 mm. en el segmento posterior del lóbulo superior. Leve derrame pleural derecho. Pequeño nodulo pulmonar de naturaleza indeterminada en el lobulo inferior derecho.